TC DE TÓRAX

HALLAZGOS:
Árbol tráqueo-bronquial principal permeable. Adenopatías supraclaviculares bilaterales, mayor a derecha, de hasta 8 mm. Grandes vasos mediastínicos de trayecto y calibre normal. Nódulos centrolobulillares, en distribución en árbol en brote, confluente hacia las bases, con algunas áreas en vidrio esmerilado y focos de relleno alveolar, mas probablemente de origen infeccioso. Escasas bronquielectasias bilaterales. No se observan nódulos mayores a 4 mm. No se observa derrame pleural. No se observa linfonodos mediastínicos aumentados de tamaño. Corazón de tamaño normal. Esqueleto óseo sin lesiones de aspecto agresivas.

IMPRESIÓN:
Los hallazgos descritos impresionan estar en el contexto de una bronquiolitis de causa inflamatorio-infeccioso.